TC de tórax
Hallazgos: Árbol traqueo bronquial principal permeable. Pulmones adecuadamente insuflados, bula apical derecha de 60 x 65 mm. Enfisema moderado centroacinar y paraseptal de predominio en LS. Superficies pleurales y pericardio sin alteraciones. Corazón de tamaño normal. Grandes vasos mediastínicos de trayecto y calibre normales. El tronco de la arteria pulmonar mide 27 mm. La aorta ascendente mide 33 mm. No se observan linfonodos mediastínicos aumentados de tamaño. Esqueleto torácico sin lesiones.
Impresión diagnóstica: Enfisema pulmonar. Bula apical derecha.